TC DE TÓRAX
DESCRIPCIÓN DE HALLAZGOS: Árbol tráqueo-bronquial principal permeable. Grandes vasos mediastínicos de trayecto y calibre normal. Tronco de arteria pulmonar de calibre normal, mide 25 mm. Pulmones bien insuflados, sin imágenes de condensación. Opacidad nodular mal definida, de 12mm, con fino halo en vidrio esmerilado, en el segmento superior del LII (receso preaortico), no visible en TC previa. No se observa derrame pleural. No se observa linfonodos mediastínicos aumentados de tamaño. Corazón de tamaño normal. No se observa derrame pericardico. Pequeña imagen hipodensa en el lobulo tiroídeo izquierdo, de aspecto quístico, de 3mm.
IMPRESIÓN: Opacidad focal del segmento superior del LII, de naturaleza indeterminada, posiblemente de origen inflamatorio. Se sugiere control precoz. Pequeña imagen hipodensa en el lóbulo tiroídeo izquierdo, de aspecto quístico, que se sugiere estudiar en forma dirigida.